Hallazgos:
Tráquea y bronquios fuentes permeables. Bronquiectasias cilíndricas en lóbulo superior y lóbulos inferiores, con algunos fenómenos de impactación mucosa a la vía aérea pequeña. No se observa focos de condensación. Tenues densidades en vidrio esmerilado peribronco-vasculares periféricas pulmonares derechas y en língula. Patrón de atenuación en mosaico bilateral con áreas de menor densidad vascular hipodensas en segmento ápico posterior del lóbulo superior izquierdo, língula y lóbulos inferiores, sin variaciones. No se observa nódulos sospechosos. No se observa derrame pleural. Grandes vasos mediastínicos de calibre conservado, con algunas placas de ateroma calcificadas parietales aórticas. Corazón de tamaño normal. Linfonodos mediastínicos de tamaño normal. Fracturas costales derechas de aspecto antiguo.

Impresión diagnóstica:
Examen sin evidencias de diseminación macroscópica de enfermedad de base. Signos de enfermedad a la vía aérea pequeña y bronquiolitis constrictiva. Ateromatosis cálcica aórtica.